INFORME DE TC DE TÓRAX
HALLAZGOS: Arbol traqueobronquial principal permeable. Pulmones adecuadamente insuflados, sin imágenes de condensación. Pequeño nódulo calcificado de 2 mm en el segmento basal lateral izquierdo compatible con granuloma. Pequeño nódulo sólido de 4 mm en la periferia del segmento apical derecho (IM 44), de naturaleza indeterminada. Nódulo de 3 mm en segmento superior del LII ( IM 72). Superficies pleurales y pericardio sin alteraciones. Corazón de tamaño normal. Se observan linfonodos mediastínicos aumentados de tamaño. Elementos metálicos en relación a músculo esternohioideo derecho. Esqueleto torácico sin lesiones agresivas.
IMPRESIÓN: Pequeños nódulos pulmonares de naturaleza indeterminada.